Informe de TC de tórax

Hallazgos:
Árbol traqueo-bronquial principal permeable. Densidades irregulares en el lóbulo superior derecho y lóbulo medio, periféricas, asociadas a algunas bronquiolectasias por tracción, de aspecto secuelar actínico. Enfisema pulmonar de predominio centrolobulillar moderado. No se observa imágenes de condensación ni nódulos sospechosos. Superficies pleurales y pericardio sin alteraciones. Corazón con aumento de tamaño de las aurículas. Grandes vasos mediastínicos de calibre y hiliares conservados. Dilatación de la aorta ascendente, mide 40 mm de diámetro. Ateromatosis calcificada aortocoronaria. No se identifica linfonodos mediastínicos aumentados de tamaño. No se observa lesiones óseas infiltrativas ni destructivas. Acentuada incurvación escoliótica de columna lumbar de convexidad izquierda. Hernia hiatal por deslizamiento, con ascenso del fondo gástrico hacia el tórax. Hernias de Bochdalek bilaterales que determinan protrusión del tejido adiposo retroperitoneal, sin signos de complicación. Pequeña lesión focal de aspecto quístico hepática izquierda de 3 mm.

Impresión:
Sin evidencias de diseminación secundaria. Cambios actínicos pulmonares derechos. Enfisema pulmonar bilateral. Dilatación de la aorta ascendente. Ateromatosis calcificada aortocoronaria. Hernia hiatal por deslizamiento.